Hallazgos: Árbol traqueo-bronquial principal permeable. No se identifica imágenes de condensación ni nódulos. Superficies pleurales y pericardio sin alteraciones. Corazón de tamaño normal. Grandes vasos mediastínicos de calibre y trayecto normales. No se identifica linfonodos mediastínicos aumentado de tamaño. Esqueleto torácico sin lesiones óseas traumáticas ni destructivas. Foco de enostosis en el manubrio esternal.
Impresión: Estudio sin evidencias de metástasis de primario conocido.